TC de tórax

Hallazgos:
Vía aérea principal permeable. No se observa focos de condensación. Los nódulos pulmonares que se controlan persisten estables en número y tamaño, el mayor de 4 mm en la língula. Cambios postquirúrgicos en el lóbulo inferior derecho. Persiste engrosamiento pleural nodular a derecha, con disminución de volumen del pulmón ipsilateral, también sin cambios significativos. No se observa derrame pleural. Grandes vasos mediastínicos de calibre conservado. Corazón de tamaño normal. No se observa derrame pericárdico. Linfonodos mediastínicos menores de 10 mm. No se observa adenopatías axilares ni hiliares. Esqueleto torácico sin lesiones infiltrativas.

Impresión diagnóstica:
Nódulos pulmonares bilaterales y engrosamiento pleural nodular derecho sin cambios significativos.